Tomografía computada de tórax

Hallazgos:
Árbol tráqueo-bronquial principal permeable. El nódulo del segmento superior del LII no presenta cambios significativos (7 mm). Persisten algunas bandas parenquimatosas basales de aspecto residual. Discreto enfisema centrolobulillar. Grandes vasos mediastínicos de calibre normal con algunas calcificaciones parietales aórticas y de los troncos supraaórticos. Corazón de tamaño normal con algunas calcificaciones coronarias. Linfonodos mediastínicos de tamaño normal, algunos calcificados. No se observan lesiones óseas traumáticas ni destructivas. Tiroides aumentada de tamaño mayor en el lóbulo izquierdo con nódulos bilaterales sin cambios.

Impresión:
Nódulo pulmonar solido del LII con criterios de benignidad (estable en mas de dos años de seguimiento). Ateromatosis aórtica y de troncos supraaórticos sin cambios. Bocio multinodular.